TC de tórax

Hallazgos:
Adecuada opacificación de la arteria pulmonar y de sus ramas principales. En este estudio dirigido se definen mejor los defectos de llene central que se extienden desde la bifurcación de la rama principal derecha hacia la rama para el LSD y sus segmentos, así como también el trombo de la rama interlobar que se insinuaba hacia el origen de ambos segmentos del LM. Repermeabilización del trombo que se extendía hacia la rama para el LID. No identifico otros defectos de llene en el resto del árbol arterial bronquial. Corazón de tamaño normal, con adecuada relación de las cámaras ventriculares, sin signos de sobrecarga derecha. Tronco de arteria pulmonar de calibre normal, mide 24 mm. El trombo arterial flotante adherido a la pared del arco aórtico distal y que se extiende hacia la aorta descendente, no muestra cambios significativos. Pequeña calcificación adherida a la pared aórtica en relación al trombo. Troncos del supraaórticos de origen convencional y permeables. Vía venosa central subclavia derecha con extremo distal en aurícula derecha. Árbol tráqueo-bronquial principal permeable. Foco de condensación de la língula, con realce heterogéneo. Imagen de condensación - atelectasia de los segmentos basales del lóbulo inferior izquierdo, con realce homogéneo. Se han agregado escasas opacidades nodulares mal definidas y periféricas en ambos lóbulos superiores y língula. Las bandas atelectásicas en lóbulo inferior derecho y medio, no muestran cambios. Ha aumentado el leve derrame pleural izquierdo, actualmente con componente cisural. Pericardio sin derrame. Linfonodos mediastínicos menores de 10 mm. Esqueleto torácico sin cambios.

Impresión:
Tromboembolismo pulmonar agudo central y segmentario derecho, sin signos de sobrecarga del VD. Trombo arterial del arco aórtico, sin cambios. Se ha hecho evidente un foco de condensación en la língula y posiblemente del lóbulo inferior derecho. Nódulos pulmonares periféricos mal definidos bilaterales, que pueden ser de origen embólico infeccioso. Leve derrame pleural izquierdo, de mayor cuantìa.